Hallazgos: Traquea y vía aérea central permeable. Persiste compromiso pulmonar difuso, con múltiples focos de consolidación bilaterales, algunos de los cuales se han cavitado. Ha disminuido el derrame pleural. Se han hecho evidentes múltiples lesiones cavitadas, con nivel hidroaéreo en el lóbulo inferior izquierdo. Aorta y arteria pulmonar de calibre normal. Corazón de tamaño conservado. No observo neumotórax.